Tomografía computada de tórax

Descripción de hallazgos:
Vía aérea principal permeable. Bandas atelectásicas subsegmentarias en lóbulo inferior derecho. Nódulo sólido de 5 mm en el lóbulo superior izquierdo (imagen 48). No se observan imágenes de condensación. Superficies pulmonares y pericárdicas sin alteraciones. Corazón de tamaño normal. Grandes vasos mediastínicos de calibre y trayecto normal. El tronco de la arteria pulmonar mide 28 mm, y la aorta ascendente mide 29 mm. No se observan adenopatías mediastínicas esqueleto torácico sin lesiones destructivas.

Impresión:
Nódulo pulmonar del lóbulo superior izquierdo, con mayor probabilidad un hallazgo benigno.